TC de tórax
Hallazgos: Árbol tráqueo-bronquial principal permeable. Grandes vasos mediastínicos de trayecto y calibre normal. Pulmones bien insuflados, sin imágenes de condensación ni nódulos. Se identifican en el segmento anterior del LSD, un grupo de lesiones quisticas separadas por finos tabiques, que en total sus diámetros máximos mide 3,4 x 3,5 cm. La mayor de las lesiones mide de 15 mm. de diámetro. No se observa derrame pleural. No se observa linfonodos mediastínicos aumentados de tamaño. Corazón de tamaño normal.
Impresión diagnóstica: Lesiones quisticas agrupadas en segmento anterior del LSD, que impresionan corresponder a una malformación adenomatoidea - quistica.